HALLAZGOS:
Artefacto de movimiento que hacia las bases pulmonares. Sonda de trayecto esófago-gástrico. Catéter venoso central yugular derecho con extremo en vena cava superior. Tubo traqueal bien situado. Enfisema pulmonar centrolobulillar y paraseptal, sin cambios. Persiste una extensa condensación en el lóbulo inferior derecho. Con uso de contraste la captación es heterogénea con áreas de menor densidad, sin signos de excavación. también persiste la condensación peribronquial en el lóbulo superior derecho. Ha aparecido una condensación con atelectasia en el segmento basal posterior del LII. Algunos de los focos de vidrio esmerilado descritos se aprecian menos definidos y de menor densidad. No se visualiza el derrame pleural derecho descrito previamente. Ha aparecido derrame pleural izquierdo leve. No se observa neumotórax. Corazón de tamaño normal. Pericardio sin alteraciones. Grandes vasos mediastínicos de trayecto conservado. Ateromatosis aórtica con placa de superficie irregular, ulcerada, en el arco aórtico. Adenopatías hiliares derechas y subcarinal de hasta 16 mm Esqueleto torácico sin lesiones óseas infiltrativas. Cambios degenerativos de la columna vertebral.

IMPRESIÓN DIAGNÓSTICA:
Persiste la condensación en lóbulo superior e inferior derecho sin variaciones. Aparición de una condensación basal izquierda. Leve derrame pleural izquierdo. Enfisema pulmonar.